TOMOGRAFÍA COMPUTADA DE TÓRAX
HALLAZGOS: Vía aérea central principal permeable. Signos de lobectomía superior izquierda y elementos de sutura en hilio izquierdo. Finas bandas parenquimatosas izquierdas, de aspecto cicatricial. No se observan imágenes de condensación. Pequeñas opacidades nodulares subpleurales o adosadas a las cisuras y de morfología poligonal de hasta 6 mm, con el aspecto de linfonodos intrapulmonares y sin cambios significativos. No han aparecido nódulos pulmonares de aspecto sospechoso. Pericardio sin alteraciones. No se observa derrame pleural. Grandes vasos mediastínicos de calibre y trayecto conservados. Mínimas placas ateromatosas en origen de arteria subclavia izquierda. Reservorio de quimioterapia en región pectoral izquierda, con extremo distal del catéter en vena cava superior. Corazón de tamaño normal. Calcificaciones en vasos coronarios. No se identifican linfonodos mediastínicos ni axilares aumentados de tamaño. Esqueleto torácico sin lesiones de aspecto infiltrativo ni destructivo evidentes.
IMPRESIÓN: Cambios post lobectomía superior izquierda. Examen sin evidencias de diseminación torácica de primario conocido. Ateromatosis coronaria y de vasos supraaórticos.